Tomografía computada de tórax
Hallazgos: Tubo de traqueostomía bien posicionado, sin cambios. Secreciones en vía aérea, especialmente proximal a la traqueostomía. Artefacto de movimiento respiratorio en las bases pulmonares. Han disminuido en extensión los focos de condensación, persisten algunos periféricos en segmentos posterior del lóbulo superior derecho, lóbulo inferior derecho y en segmento apicoposterior del lóbulo superior izquierdo. Persisten los cambios fibróticos pulmonares bilaterales extensos, mayor hacia las bases y a derecha, se caracterizan por bronquiectasias y bronquielectasias por tracción, retículo periférico y áreas de panalización, estas últimas en el lóbulo superior derecho. Enfisema pulmonar paraseptal, con algunos quistes de mayor tamaño en los ápices. Leve hidroneumotórax izquierdo y leve neumomediastino, ambos de leve menor cuantía. Derrame pleural laminar derecho. Corazón y grandes vasos mediastínicos sin variaciones. Sin derrame pericárdico. Catéter venoso central de inserción periférica izquierdo con extremo distal en vena cava superior. No han aparecido adenopatías. Linfonodo subcarinal calcificado. Sonda enteral con extremo distal en esófago distal. Bocio difuso.
Impresión: Disminución de los focos de condensación bilaterales. Leve hidroneumotórax izquierdo y leve neumomediastino, en disminución. Derrame pleural laminar derecho. Resto del estudio sin cambios significativos.